TC de tórax
Descripción de hallazgos: Vía aérea principal permeable. No se observa focos de condensación ni nódulos pulmonares de carácter sospechoso. Bandas atelectásicas en los lóbulos inferiores. Derrame pleural laminar bibasal. Grandes vasos mediastínicos de calibre conservado. Corazón de tamaño normal. No se observa derrame pericárdico. No se identifica adenopatías. Esqueleto torácico sin lesiones destructivas.
Impresión diagnóstica: Sin hallazgos significativos.